Tomografía computada de tórax

Hallazgos:
Válvula aórtica tricúspide de velos finos no calcificados con apertura sistólica normal. Los diámetros de la raíz aórtica son: Anillo 19 x 15.5 mm. Senos 24 mm. Unión seno tubular 20 mm. Aorta ascendente tubular mide 23 mm. Arco aórtico a izquierda, de calibre normal, como variante presenta orígen independiente de la vertebral izquierda desde el arco distal. No hay engrosamiento ni estenosis de los troncos supraaórticos. Aorta descendente torácica proximal de calibre normal. A partir leve de la a nivel del origen de la vena pulmonar superior izquierda se inicia un engrosamiento parietal concéntrico de realce con contraste, que respecto a estudio previo ha aumentado tanto extensión craneocaudal como en la mitad del engrosamiento y la estenosis asociada, a nivel de gran calibre del lumen a este nivel de de 10 mm. No se observa aparente realce adventicial ni aumento de atenuación del tejido adiposo adyacente. Tronco de la arteria pulmonar mide 18 mm de diámetro. No se observan defectos de llene en el árbol arterial pulmonar compatibles con trombos. Corazón de tamaño normal, con relación VD/VI < 1. Superficie pleural y pericardio sin alteraciones. Árbol traqueo-bronquial principal permeable. No se observa imágenes de condensación ni nódulos sospechosos. No se identifican adenopatías mediastínicas. Esqueleto torácico sin lesiones de aspecto agresivo.

Impresión:
Control Arteritis de Takayasu con aumento del compromiso segmentario de aorta descendente torácica caracterizado por engrosamiento parietal asociado a estenosis. No se observa de actividad actual de la enfermedad en troncos supraaórticos.